Informe de TC de tórax
Hallazgos: Tráquea y bronquios principales permeables, de calibre y trayecto conservado. Grandes vasos mediastínicos de calibre y trayecto normales. La aorta ascendente mide 29 mm., la aorta descendente mide 20 mm. Tronco de la arteria pulmonar mide 26 mm. El corazón es de tamaño normal. No se observa derrame pericárdico. No se observa linfonodos mediastínicos aumentados de tamaño. El esófago se encuentra dilatado, con contenido líquido y algunas burbujas de aire en su lumen. Hacia el tercio medio se observa un engrosamiento parietal concéntrico de 2 cm de longitud x 5 mm de grosor irregular que se correlaciona con el diagnóstico de referencia. Las estructuras adyacentes (aorta, aurícula izquierda y vena pulmonar izquierda) se observan normales. Nódulo de 4 mm en el segmento medial del lóbulo medio. Nódulo de 2 mm en el segmento superior del LII No se observa derrame pleural ni neumotórax. Las superficies pleurales no presentan áreas de engrosamiento. No se observan nódulos pulmonares. El examen en ventana ósea no evidencia lesiones líticas ni blásticas.
Impresión: Neoplasia esofágica a nivel del tercio medio Nódulos pulmonares de naturaleza indeterminada.